Descripción de hallazgos: Tráquea y bronquios permeables, de calibre normal. Leve engrosamiento bronquial. No se observan focos de condensación o de vidrio esmerilado. Opacidades atelectásicas posteriores. Leve derrame pleural izquierdo no tabicado. Aorta torácica de calibre conservado. El tronco de la pulmonar mide 31 mm. Aterosclerosis aórtica y coronaria. Corazón de tamaño normal. Prótesis valvular. Linfonodos hiliares y mediastínicos de tamaño normal. No se identifican lesiones óseas. Suturas metálicas esternales.
Impresión: Examen sin evidencias de neumonia. Leve derrame pleural izquierdo. Prótesis valvular. Aterosclerosis aórtica y coronaria.